Tomografía computada de tórax
Hallazgos: Catéter con reservorio en pared torácica derecha, sin cambios. Catéter subclavio izquierdo, con extremo distal en aurícula derecha. Se ha retirado tubo de pleurostomía derecha. Árbol traqueo-bronquial principal permeable. Persiste el neumotórax izquierdo tabicado, de similar cuantía. No se identifica neumotórax a derecha. Prácticamente ha desaparecido derrame pleurala izquierda. Leve derrame pleural derecho, de menor cuantía, con material de pleurodesis. Nódulo paracisural derecho de 5 mm y opacidad triangular periférica basal derecha, de 7 mm, sin cambios. Atelectasias subsegmentarias basales izquierdas, de menor magnitud. Estructuras mediastínicas desplazadas hacia la izquierda, sin cambios. No se observan adenopatías mediastínicas. Resto sin variaciones significativas.